TOMOGRAFÍA COMPUTADA DE TÓRAX
HALLAZGOS: Árbol traqueo-bronquial principal permeable. Atelectasias pasivas subsegmentarias del LM, língula y segmento posterior basal izquierdo asociadas a bronquiectasias por tracción, de aspecto secuelar, sin cambios significativos. No se observa focos de condensación ni áreas de vidrio esmerilado. Nódulos descritos en estudios previos (imágenes 126, 127 y 188), sin cambios respecto a examen previo. Reservorio de quimioterapia en región pectoral derecha, con extremo distal en vena cava superior Superficies pleurales y pericardio sin alteraciones. Corazón de tamaño normal. Grandes vasos mediastínicos de calibre y trayecto normales. Esqueleto sin lesiones traumáticas ni infiltrativas visibles. Resto del estudio sin cambios significativos.
IMPRESIÓN: Regresión del área de vidrio esmerilado visualizado en tomografía del 27.05.16. Nódulos pulmonares derechos sin cambios.